INFORME DE TC DE TÓRAX
DESCRIPCIÓN DE HALLAZGOS: Examen técnicamente adecuado, con buena opacificación de la arteria pulmonar y sus ramas. Presenta artefacto de movimiento. En éstas condiciones, no se observan defectos de llene en el árbol arterial pulmonar compatibles con trombos. Tronco de la arteria pulmonar de 25 mm de diámetro. Cámaras cardiacas de tamaño conservado, con relación VD/VI < 1. Pericardio sin alteraciones. Anterior a la arteria subclavia derecha se identifica un hematoma, con foco de extravasación del medio de contraste desde una rama pequeña de la arteria subclavia. Se identifican dos catéteres venosos subclavios con sus extremos vena cava superior. El resto de los grandes vasos mediastínicos no muestran alteraciones. No se observan linfonodos mediastínicos aumentados de tamaño. Moderado derrame pleural bilateral. Atelectasias parciales de los segmentos posterior y apico-posterior del los lóbulos superiores y ambos lóbulos inferiores. Atelectasia subsegmentaria lingular. Engrosamiento intersticial liso en ambos lóbulos superiores y língula. Árbol traqueo-bronquial principal permeable, con tubo traqueal bien posicionado. Fracturas en los arcos costales anteriores D2, D3, D4 y D5 bilaterales, de predominio a derecha y D6 derecha, fractura no desplazada del cuerpo del esternón. Enfisema de las partes blandas esternales inferiores. Placas y tornillos estabilizando los cuerpos vertebrales de D12-L1. Sonda enteral con extremo distal en estómago.
IMPRESIÓN: Examen sin evidencias de tromboembolismo pulmonar. Derrame pleural bilateral de moderada cuantía, asociado a atelectasias parciales de predominio en ambos lóbulos inferiores. Engrosamiento intersticial liso, sugerentes de congestión pulmonar. Hematoma subclavio derecho con un pequeño foco de sangrado activo. Tubo traqueal y catéteres venosos subclavios bien posicionados. Fracturas costales anteriores y del cuerpo esternal.